Informe de TC de tórax

Descripción de hallazgos:
Árbol tráqueo-bronquial principal permeable. Grandes vasos mediastínicos de trayecto y calibre normales. Arteria pulmonar mide 29mm de diámetro. Atelectasia lobar inferior izquierda y de segmento basal posterior derecho. Resto del parénquima sin lesiones. Neumotórax laminar bilateral. Derrame pleural bilateral de predominio a derecha, y con contenido denso a izquierda sugerente de elementos hemáticos. No se observa linfonodos mediastínicos aumentados de tamaño. Corazón de tamaño normal. derrame pericardico moderado. Tubos de drenajes pleural darecho bien situado, el izquierdo en situación intrapulmonar en LII. Sonda nasogástrica avanzada hasta estómago.

Impresión:
Hemoneumotórax izquierdo. Hidroneumotórax derecho. Atelectasia bibasales. Derrame pericardico.